Tomografía computada de tórax
Hallazgos: Árbol tráqueo bronquial principal permeable. Pulmones bien insuflados. Se observa opacidad en vidrio esmerilado con patrón reticular subpleural periférico, bilateral, homogéneo, con un mayor predominio hacia las bases. A nivel del segmento anterior del lóbulo superior izquierdo se asocia además a un patrón retículo intralobulillar y bronquiectasias por tracción. No se observa derrame pleural. Suturas esternales metálicas. Corazón de tamaño normal con clips quirúrgicos de revascularización miocárdica. Aorta de calibre normal con múltiples calcificaciones parietales. No se observan adenopatías mediastínicas.
Impresión: Enfermedad pulmonar intersticial con patrón sugerente de NSIP. Dado el antecedente de uso de amiodarona, no se puede descartar una manifestación menos habitual de toxicidad.